Informe de TC de tórax
Antecedentes clínicos de miopatía inflamatoria. Se dispone tomografía computada del 2012 para comparar. Hallazgos. Tráquea y bronquios de calibre normal, permeables. Nódulo pulmonar sólido de 5 mm en segmento apicoposterior del lóbulo superior izquierdo (imagen 45), sin cambios. No se han agregado otros nódulos pulmonares ni se identifica áreas de condensación. No se observa derrame pleural. Corazón de tamaño normal. Arteria pulmonar y aorta de calibre normal, con placas ateroma parcialmente calcificadas, así como en los troncos supraaórticos. No se han agregado adenopatías en mediastino. No se identifica lesiones óseas. Clip metálico en mama derecha.
Impresión: Nódulo pulmonar del lóbulo superior izquierdo, que no evidencia cambios desde 2012. Resto sin variación.